TOMOGRAFÍA COMPUTADA DE TÓRAX

DESCRIPCIÓN DE HALLAZGOS:
Árbol traqueobronquial principal permeable. Tubo traqueal aproximadamente a 33 mm de la carina. Pulmones poco insuflados. Múltiples focos de condensación y opacidades en el esmerilado que comprometen todos los lóbulos pulmonares de predominio periférico subpleural y en menor cuantía peribroncovasculares, con mayor compromiso del aspecto posterior de ambos campos pulmonares y del lóbulo superior izquierdo. Se asocian a disminución de volumen de predominio hacia las bases. Corazón de tamaño normal. Grandes vasos mediastínicos de calibre conservado. Calcificaciones parietales en el arco aórtico y en arteria subclavia izquierda. Tronco de la arteria pulmonar de 29 mm. Vías venosas centrales yugular derecha y subclavia izquierda con extremos distales en vena cava superior. Pericardio fino, sin derrame. Leve derrame pleural bilateral. Adenopatías paratraqueales superiores derechas e inferiores bilaterales de hasta 13 mm. Adenopatías hiliares derechas de hasta 11 mm. Esqueleto torácico sin lesiones agresivas evidentes. Cambios degenerativos en columna dorsal. Sonda enteral con extremo distal en el fondo gástrico.

IMPRESIÓN:
Neumonía multifocal con patrón compatible con neumonía covid 19. Leve derrame pleural bilateral. Adenopatías mediastínicas e hiliares, posiblemente reactivas. Ateromatosis aórtica supra aórtica.